Informe de TC de tórax
Hallazgos: Árbol traqueobronquial principal permeable. No observo focos de condensación ni nódulos pulmonares de aspecto sospechoso. Superficies pleurales y pericardio sin alteraciones. Grandes vasos mediastínicos de calibre normal. Como variante anatómica se observa la arteria subclavia derecha aberrante con curso retro esofágico. Algunas placas ateromatosas hipodensas parcialmente calcificadas en el arco y aorta descendente y en subclavia derecha aberrante. Corazón de tamaño normal. No se observan linfonodos mediastínicos aumentados de tamaño. No identifico lesiones óseas de aspecto agresivo. Nódulo tiroideo izquierdo hipodenso de 8 mm.
Impresión: Ateromatosis aórtica y de vasos supraaórticos. Nódulo tiroideo izquierdo.